Tomografía computada de tórax

Hallazgos:
Árbol traqueo-bronquial principal permeable. No se observan focos de condensación. Nódulos menores a 3 mm en el segmento anterior del lóbulo superior derecho(imagen 62) y otro en el segmento lateral del lóbulo inferior izquierdo (imagen 120), de aspecto inespecífico. Pleura y pericardio sin alteraciones. Corazón de tamaño normal. Aorta, arterias pulmonares y vena cava superior, de calibre y configuración habitual. En la vena cava inferior se observa extenso trombo tumoral que ocluye completamente el lumen y se insinúa en aurícula derecha. Venas ácigos e intercostales dilatadas y vena esofágica inferior de aspecto varicosa. No se observan linfonodos mediastínicos mayores a 10 mm. Esqueleto torácico sin lesiones destructivas.

Impresión:
Pequeños nódulos pulmonares de aspecto indeterminado. Trombosis tumoral de la vena cava inferior insinuándose en aurícula derecha.